Hallazgos:
Árbol tráqueo-bronquial principal permeable. Grandes vasos mediastínicos de trayecto y calibre normal. Corazón de tamaño normal. No se observa linfonodos mediastínicos aumentados de tamaño. Pulmones bien insuflados, sin sombras de condensación. Pequeños nódulos de ubicación subpleural en segmentos basales anterior y lateral derechos, sin variaciones al comparar con exámenes previos. El nódulo descrito en el segmento lingular inferior ya no es evidente en este control. No se observa derrame pleural ni pericardico.

Impresión:
Pequeños nódulos basales derechos de aspecto benigno, sin variaciones. Desaparición del nodulo lingular.